TC DE TÓRAX

HALLAZGOS:
Árbol tráqueo bronquial principal permeable. Grandes vasos mediastínicos de trayecto y calibre normal. Pulmones adecuadamente insuflados, no se observan imágenes de condensación. Nódulo calcificado de 4 mm, en segmento superior del lóbulo inferior derecho. Zonas en vidrio esmerilado bilaterales hacia posterior y ambas bases que se limpian en posición prono, compatibles con cambios por hipoventilación. Algunas imágenes lineales bi basales compatibles con atelectasia y/o lesión cicatricial. No se observan linfonodos mediastínicos aumentados de tamaño. Linfonodos axilares levemente aumentado de tamaño, el mayor de 11 mm a derecha y 13 mm a izquierda. No se observa derrame pleural. Corazón de tamaño normal. No se observa derrame pericárdico.

IMPRESIÓN DIAGNÓSTICA:
Opacidades atelectásicas subsegmentarias basales bilaterales